TC de tórax
Descripción de hallazgos: Árbol traqueo bronquial principal permeable. Grandes vasos mediastínicos de trayecto y calibre conservado. Pulmones bien insuflados, sin sombras de condensación ni nódulos. No se observa derrame pleural. No se observan linfonodos mediastínicos aumentados de tamaño. Corazón de tamaño normal. Se observa al menos 6 lesiones hepáticas redondeadas, hipodensas, la mayor de ellas ubicada en el segmento IV B de 6 cm en su diámetro mayor. Imágenes hipodensas en ambos senos renales que pueden corresponder a dilatación del sistema excretor o quistes parapiélicos
Impresión: Sin hallazgos patológicos significativos en tórax. Las alteraciones descritas en abdomen pueden estudiarse dirigidamente con ecotomografia.